TC de tórax
Descripción de hallazgos: La aorta ascendente se observa dilatada con un diámetro máximo de 6,8 cm. A nivel del plano valvular el diámetro es de 3,1 cm y la porción sinusal mide 6,7. Previo a la emergencia el tronco arterial braquiocefálico la aorta mide 3 cm. Placas de ateroma parcialmente calcificadas en la aorta ascendente. Los ostium de salida de la arteria coronaria derecha e izquierda se observan de buen calibre y nacen en sus senos de valsalva respectivos. No se observan áreas de estenosis ni placas de ateromas a este nivel. La arteria coronaria izquierda presenta un trayecto oblicuo observándose de buen calibre tanto la descendente anterior como también la arteria circunfleja en su región más proximal. Esta última es parcialmente definida en la región lateral y distal. Arterias diagonales proximales no presentan signos de estenosis. La circulación coronaria es predominio derecho como una arteria de buen calibre, que da el ramo posterolateral y la arteria descendente posterior. No observo áreas de estenosis en la coronaria derecha. El corazón se encuentra aumentado de tamaño especialmente el ventrículo izquierdo que presenta un diámetro de alrededor de 8 cm. La aurícula izquierda se observa levemente dilatada. Las cavidades derechas presentan tamaño normal. No se aprecia derrame pericárdico. En el parénquima pulmonar no se observan focos de condensación o nódulos. Bandas atelectásicas basales. Derrame pleural bilateral. El lóbulo medio presenta disminución de su densidad y de la vascularización pulmonar, lo que puede estar dado por un trastorno de la ventilación en el segmento lateral. No se observa linfonodos mediastínicos aumentados de tamaño.
Impresión: Aneurisma de aorta ascendente con un diámetro máximo de 6,8 cm. Ateromatosis aórtica. No se observaron signos de estenosis de arterias coronarias. Corazón aumentado de tamaño a expensas principalmente del ventrículo izquierdo. Derrame pleural bilateral.